TOMOGRAFÍA COMPUTADA DE TÓRAX
DESCRIPCIÓN DE HALLAZGOS: Examen con adecuada opacificación del tronco de la arteria pulmonar y sus ramas, sin identificarse defectos de llene compatibles con trombos. Vía aérea principal permeable. No se observan focos de condensación ni nódulos sospechosos. Pequeñas opacidades de aspecto atelectásico en las regiones posteriores. No se observa derrame pleural. Corazón de tamaño normal, con ventrículo izquierdo en el límite superior. Relación VD/VI menor a 1. Mínimo derrame pericárdico. Grandes vasos mediastínicos de calibre normal, permeables. El tronco de la arteria pulmonar mide 20 mm. No se identifican adenopatías. No se observan lesiones óseas de aspecto agresivo. Hígado de contorno algo globuloso y con hipertrofia del caudado. Esplénulo de 13 mm.
IMPRESIÓN: Examen sin evidencia de tromboembolismo pulmonar. Mínimo derrame pericárdico. Algunos signos de daño hepático crónico.